TC de tórax

Hallazgos:
Árbol tráqueo-bronquial principal permeable. Pulmones bien insuflados, sin imágenes de condensación. Dos nódulos calcificados en segmentos medial y lateral del lóbulo medio de hasta 3 mm y otros dos paracisurales menores de 4 mm de con aspecto de linfonodos intrapulmonares, sin cambios. No han aparecido nuevos nódulos en este control. No se observa derrame pleural. Linfonodos mediastinicos paratraqueales inferiores derechos de hasta 11 mm.. Hay una leve variación en el tamaño no mayor de 1-2 mm. Leve dilación de aorta ascendente, mide 39 mm de diámetro, y tronco de la arteria pulmonar, mide 31 mm a nivel de la bifurcación. Aorta y arterias coronarias con calcificaciones parietales. Corazón levemente aumentado de tamaño.

Impresión:
Nódulos pulmonares derechos de aspecto benigno. Linfonodos mediastínicos levemente aumentados de tamaño. Leve dilatacion de aorta ascendente. Cardiomegalia. Ateromatosis cálcica de la aorta y coronarias.